TC DE TÓRAX
HALLAZGOS: No se observan cambios en el pequeño nódulo periférico de 3 mm ubicado en el lóbulo medio. No se observan otros nódulos. Superficies pleurales normales. Grandes vasos de configuración y calibre conservado. Corazón de tamaño normal. Linfonodos mediastínicos de tamaño y estructura normal. Pequeño traqueocele superior derecho.
IMPRESIÓN: Pequeño nódulo pulmonar derecho sin cambios al comparar con estudio previo en Noviembre del 2009.